Informe de TC de tórax
Hallazgos: Examen técnicamente adecuado con opacificación de la arteria pulmonar en nivel óptimo. No se observa defectos de llene sugerentes de tromboembolismo pulmonar. La arteria pulmonar mide 26 mm. La aorta ascendente mide 32 mm. Algunas placas de ateroma calcificadas a nivel del arco aórtico, origen de arteria subclavia izquierda y aorta descendente. Dilatación aneurismática de 34 mm de la aorta descendente torácica distal, parcialmente trombosada. Presenta una extensión de 46 mm. Linfonodos retrocrurales derechos de hasta 10 mm. Linfonodos hiliares derechos de hasta 11 mm, algunos izquierdos calcificados. Corazón aumentado de tamaño, a expensas de cavidades izquierdas. Relación VD - VI menor de 1. Presenta calcificación de los velos valvulares aórticos y del anillo mitral. Leve cantidad de líquido pericárdico. Árbol tráqueo-bronquial principal permeable. No se observan imágenes de condensación, derrame pleural ni neumotórax. Mínimo engrosamiento pleural basal bilateral, inespecífico Discreto engrosamiento septal del lóbulos superiores. Pequeño quiste pulmonar de 4 mm en segmento apical del LSD, inespecífico. Pequeños nódulos pulmonares derechos de 3 mm (imagen 77 y 198). Nódulo bilobulado de 7 mm en el segmento basal posterior de LID (imagen 197). Bandas densas en lóbulo medio y LSI, que pueden corresponder a atelectasias subsegmentarias o cicatrices. Hernia hiatal por deslizamiento. Imagen hipodensa de aspecto quístico esplénica de 11 mm.
Impresión diagnóstica: Examen sin evidencias de tromboembolismo pulmonar. Dilatación aneurismática de la aorta torácica distal. Cardiomegalia. Mínimo edema intersticial pulmonar. Pequeños nódulos pulmonares derechos de naturaleza indeterminada Linfonodos retrocrurales e hiliares derechos levemente aumentados de tamaño. Ateromatosis cálcica aórtica y de troncos supraaórticos. Hernia hiatal.